Hallazgos:
Árbol tráqueo-bronquial principal permeable. No hay imágenes de condensación. Nódulos pulmonar sólido en el segmento apicoposterior del LSI de 10 mm , sin cambios. El nódulo del segmento basal lateral del LID presenta un leve mayor diámetro, mide 11 mm en este control y medía 9 mm (imagen 223). Otros dos nódulos sólidos en segmento superior del LID, de 5 mm, sin variaciones significativas. Múltiples pequeños nódulos bilaterales de hasta 4 mm, de similar número y tamaño. Mínimo enfisema paraseptal. Superficies pleural y pericárdica sin alteraciones. Corazón de tamaño normal. Grandes vasos mediastínicos de calibre normal. Arteria subclavia derecha aberrante, y origen de ambas carótidas comunes en un tronco común que nace directamente del arco aórtico como variantes anatómicas. Placas calcificadas en el arco aórtico y aorta descendente. No se observa linfonodos mediastínicos aumentados de tamaño. Se ha hecho visible un aumento de tamaño de ganglio hiliar derecho que medía 4 mm y mide 9 mm en este control. Esqueleto torácico sin lesiones traumáticas ni infiltrativas evidentes.

Impresión:
Nódulo pulmonar derecho de leve mayor diámetro que en estudio anterior. Resto los nódulos sin cambios. Aumento de tamaño de ganglio hiliar derecho. Resto del examen sin cambios significativos.